INFORME DE TC DE TÓRAX

HALLAZGOS:
Árbol traqueobronquial principal permeable. Se ha retirado tubo traqueal. Persisten focos de vidrio esmerilado bilaterales de predominio peribroncovascular, con leve menor extensión y menor densidad. Mayor reexpansión del lóbulo inferior izquierdo, actualmente persiste atelectasia subsegmentaria basal lateral y posterior. Derrame pleural laminar izquierdo. Grandes vasos mediastínicos de calibre normal. Corazón de tamaño normal, no se ha agregado derrame pericárdico. Sin linfonodos mediastínicos aumentados de tamaño. Catéteres venosos yugulares derechos con extremos distales en vena cava superior y en aurícula derecha. Catéter venoso izquierdo con extremo distal en aurícula derecha. Se ha retirado sonda enteral. Rasgos de fracturas costales anteriores sin cambios.

IMPRESIÓN:
Control de neumonía multifocal, con leve menor extensión y menor densidad de los focos de vidrio esmerilado. Reexpansión del LII. Resto del estudio sin cambios significativos.